Tomografía computada de tórax
Antecedentes: Trombosis venosa cerebral. Obs síndrome paraneoplásico.
Hallazgos: Tráquea y bronquios permeables, de calibre conservado. Secreciones en la tráquea. No se observan focos de condensación ni nódulos sospechosos. Pequeña opacidad en vidrio esmerilado subpleural basal derecha y en el lóbulo superior izquierdo peribronquiales. No se observa derrame pleural. Aorta torácica y tronco de la arteria pulmonar de calibre conservado. Aterosclerosis aórtica. Corazón de tamaño normal. No se observan adenopatías mediastínicas o hiliares. Hernia hiatal por deslizamiento.
Impresión: Examen sin hallazgos sugerentes de enfermedad neoplásica en el tórax. Escasas opacidades en vidrio esmerilado en el parénquima, posiblemente de origen inflamatorio. Hernia hiatal..